Informe de TC de tórax

Hallazgos:
Árbol traqueo-bronquial principal permeable. Pulmones adecuadamente insuflados, sin imágenes de condensación. Elementos intersticiales con un patrón reticular de distribución periférica, de predominio en las bases, bilateral con mayor compromiso a derecha asociado a bronquiectasias y bronquiolectasias por tracción. Nódulo pulmonar sólido de bordes espiculados de 18 mm ubicado en el segmento basal posterior del LID. No se observa derrame pleural. Mínimo derrame pericárdico. Corazón de tamaño normal. Grandes vasos mediastínicos de trayecto y calibre normales. Adenopatias paratraqueal inferior izquierda, hiliares derechas y paracardiaca derecha, de hasta 10 mm. Lesión ósea de comportamiento mixto de predominio osteoblástico que afecta el tercio inferior del cuerpo del esternón y el quinto arco costal derecho en su aspecto posterior, este último con una extensión de hasta 90 mm. Resto del esqueleto torácico sin lesiones traumáticas ni infiltrativas evidentes. Reservorio de quimio terapia en el región pectoral derecha con catéter cuyo extremo distal se encuentra en aurícula derecha.

Impresión:
Cáncer pulmonar derecho con adenopatías mediastinicas e hiliares según lo descrito, asociado lesiones mixtas del quinto arco costal derecho y cuerpo de esternón compatibles con implantes secundarios. Signos de enfermedad pulmonar intersticial difusa de tipo fibrosa.